TOMOGRAFÍA COMPUTADA DE TÓRAX

DESCRIPCIÓN DE HALLAZGOS:
Se logra adecuado contraste a nivel de arteria pulmonar y ramas segmentarias. Defecto de llene compatible con trombo en rama segmentaria del basal posterior derecha. Arteria pulmonar a nivel de la bifurcación de calibre normal. Cámaras cardiacas de tamaño normal, sin desviación de septo y con relación VD/VI menor a 1. Árbol tráqueo-bronquial principal permeable, con signos de hipoinsuflación. Grandes vasos mediastínicos de calibre normal. Como variante la arteria carótida izquierda se origina en un tronco común con el tronco braquiocefálico derecho. Pulmones hipoinsuflados. Presenta condensación sin imágenes de condensación y áreas de vidrio esmerilado en hemitorax izquierdo comprometiendo segmentos basales, del lóbulo superior y parte de língula. Calcificación de 7 mm en segmento basal posterior. Leve derrame pleural izquierdo. Linfonodo hiliar izquierdo de 11 mm. No se observan linfonodos mediastínicos aumentados de tamaño.

IMPRESIÓN:
Tromboembolismo de rama segmentaria basal posterior derecha. Condensación de lóbulo inferior y parcialmente de lóbulo superior izquierdo asociado a derrame pleural.